Tomografía computada de tórax

Hallazgos:
Válvula aórtica tricúspide, sin calcificación significativa. Raíz de la aorta de calibre normal. Aorta torácica permeable y de calibre conservado en todos sus segmentos, con moderada ateromatosis mixta en todos sus segmentos, siendo algo mayor en el arco y en aorta descendente. No se identifican imágenes sugerentes de hematomas intramurales ni flaps de disección. Normal origen de los vasos coronarios, con numerosas placas calcificadas y stent en circunfleja. Troncos supraaórticos permeables y de calibre normal, con placas ateromatosas mixtas y sin estenosis significativas. Origen común del tronco arterioso y de la carótida común izquierda como variante anatómica. Segmento visible de la aorta abdominal permeable, con ateromatosis mixta concéntrica. Las ramas abdominales visibles también muestran placas ateromatosas. Tronco de la arteria pulmonar de 32 mm. Corazón aumentado de tamaño, con dilatación de ambas aurículas. Pericardio fino, sin derrame. Leve derrame pleural bilateral, sin signos de loculación. Vía aérea central principal permeable. Engrosamiento bronquial bilateral, mayor hacia lóbulos inferiores. Artefacto de movimiento respiratorio que limita la evaluación parenquimatosa, contexto no identifico focos de condensación. Pequeño nódulo en lóbulo superior izquierdo de 7 mm, inespecífico. Engrosamiento liso bilateral de los septos de predominio en bases pulmonares, de aspecto congestivo. Adenopatías, algunas con pequeñas calcificaciones, en espacios prevascular de 11 mm, paratraqueales superiores derechas e inferiores bilaterales de hasta 17 mm y subcarinales de hasta 19 mm. Esqueleto torácico sin lesiones agresivas evidentes. Cambios degenerativos en columna dorsal. En segmentos visibles del abdomen se identifican signos de nefropatía crónica e imágenes densas en porción declive de la vesícula biliar, que pueden corresponder a litiasis.

Impresión:
Estudio sin signos de síndrome aórtico agudo. Signos de congestión pulmonar. Cardiomegalia con dilatación bi auricular. Leve derrame pleural bilateral. Enfermedad ateromatosa coronaria. Extensa ateromatosis aórtica y de sus ramas. Leve dilatación del tronco de la arteria pulmonar. Adenopatías mediastínicas bilaterales de naturaleza indeterminada. Signos de nefropatía crónica y colecistolitiasis.